TC de tórax

Descripción de hallazgos:
Árbol traqueo-bronquial principal permeable. Engrosamiento de paredes bronquiales en los lóbulos inferiores, mayor a izquierda. Dilatación bronquial focal en el segmento apical del lóbulo superior derecho. Algunos nódulos centrolobulillares mal definidos confluentes en los segmentos superior y basal posterior del lóbulo inferior derecho y en los segmentos superior, basal lateral y basal posterior del lóbulo inferior izquierdo. Nódulo sólido de 3 mm en el segmento basal anteromedial del lóbulo inferior izquierdo (imagen 211). No se observa imágenes de condensación. Superficies pleurales y pericardio sin alteraciones. Corazón de tamaño normal. Grandes vasos mediastínicos de trayecto y calibre normales. No se observa linfonodos mediastínicos aumentados de tamaño. Adenopatías axilares derechas de hasta 39 mm de diámetro mayor. Esqueleto torácico sin lesiones traumáticas ni infiltrativas evidentes. Hígado disminuido de tamaño, con hipertrofia relativa del lóbulo izquierdo y caudado, de bordes nodulares.

Impresión diagnóstica:
Signos de bronquiolitis infecciosa de lóbulos inferiores. Pequeño nódulo pulmonar izquierdo, de naturaleza indeterminada. Adenopatías axilares derechas. Signos de daño hepático crónico.